INFORME DE TC DE TÓRAX
HALLAZGOS: Árbol traqueo bronquial principal permeable. Amputación del bronquio segmentario basal medial del LID. Los bronquios de los segmentos basal anterior, lateral y posterior son visibles hasta ramas subsegmentarias. Condensación de los segmentos basales del LID, con sutura metálica en su espesor. Moderado derrame pleural derecho de aspecto loculado que se extiende desde la base hasta la altura del arco aortico, con algunas burbujas en su espesor. Pulmón izquierdo adecuadamente insuflado y expandido. Nodulos calcificados de aspecto residual en ambos lobulos superiores. No se observan signos de neumotórax. Vasos mediastínicos de calibre y trayecto conservado. No se observan linfonodos mediastínicos mayores a 10 mm.
IMPRESIÓN: Segmentectomía del LID. Focos de condensación en el LID. No es posible precisar si estos corresponden a cambios post quirúrgicos o focos neumónicos. Derrame pleural derecho de aspecto loculado de moderada cuantía, con burbujas de gas en su espesor.